Informe de TC de tórax

Descripción de hallazgos:
Examen técnicamente adecuado, con adecuada opacificación de la arteria pulmonar y sus ramas. No se observan defectos de llene en el árbol arterial pulmonar compatibles con trombos. Tronco de la arteria pulmonar de 25 mm de diámetro. Cámaras cardiacas de tamaño conservado, con relación VD/VI < 1. Pericardio sin alteraciones. Ateromatosis cálcica de arterias coronarias. Árbol traqueo bronquial permeable. No se observa focos de condensación ni nódulos sospechosos. Pleura sin alteraciones. Resto de grandes vasos mediastínicos de trayecto y calibre normales. No se observan linfonodos mediastínicos aumentados de tamaño. No se observan lesiones infiltrativas óseas.

Impresión:
Examen sin evidencia de tromboembolismo pulmonar. Ateromatosis cálcica de arterias coronarias.